Tomografía computada de tórax
Hallazgos: Árbol traqueo-bronquial principal permeable. Aumento del diámetro anteroposterior de la tráquea. Pequeña opacidad del lóbulo medio, presente en exámenes previos, sin variaciones. Tenue retículo periférico, con algunos focos de atenuación en vidrio esmerilado parcheado e imágenes de impactación mucosa, con bronquiolectasias aisladas. Pequeño nódulo cisural derecho de 3 mm (Imagen 176), con características de linfonodo típico y sin cambios. No se observan nódulos sospechosos mayores de 3 mm. Enfisema moderado, de predominio centrolobulillar y distribución mayoritaria en lóbulos superiores. No se observa derrame pleural. Corazón de tamaño normal. Pericardio sin alteraciones. Grandes vasos mediastínicos permeables. Ateromatosis aortocoronaria. . No se observan linfonodos mediastínicos aumentados de tamaño. Esqueleto torácico sin evidencia de lesiones traumáticas ni destructivas, con cambios degenerativos multisegmentarios. Cambios post quirúrgicos en el esófago distal, con ascenso de asa de anastomosis al tórax a través del hiato esofágico. Reservorio de quimioterapia en región supraclavicular derecha, conectado a catéter con extremo distal en vena cava superior.
Impresión diagnóstica: No se observa diseminación en tórax de primario conocido. Enfisema pulmonar moderado, de predominio centrolobulillar. Tenue retículo y vidrio esmerilado parcheado, que pueden estar en contexto de bronquiolitis respiratoria. Resto del examen sin variaciones significativas.